Tomografía computada de tórax

Hallazgos:
Vía aérea central permeable. Escasas secreciones traqueales bajas. Engrosamiento de las paredes bronquiales. Disminución de volumen pulmonar, de predominio en lóbulos superiores. Opacidades parcheadas en vidrio esmerilado periféricas y peribroncovasculares en lóbulos superiores, mayor a derecha, algunas de ellas determinan bronquiectasias por tracción. Vidrio esmerilado perihiliar bilateral y aspecto posterior de lóbulos inferiores. Atelectasia en banda en LSI y parciales pasivas en ambos lóbulos inferiores. No se observa nódulos sospechosos en parénquima evaluable. Moderado derrame pleural bilateral, de densidad líquida y distribución libre, mayor a izquierda. Corazón de tamaño normal. Leve derrame pericárdico. Grandes vasos mediastínicos de trayecto y calibre normal. Catéter venoso epicutáneo derecho con extremo distal en unión cavo-atrial. Adenopatías retrocrurales bilaterales de hasta 28 x 16 mm, adenopatía paratraqueal superior derecha de 11 mm, cervical baja izquierda de 16 mm y epipericárdica derecha de 16 mm todas de menor tamaño. Pequeñas axilares bilaterales de hasta 12 mm a izquierda y en cadena mamaria interna derecha (4) de hasta 8 mm estables. En porciones visibles de abdomen se observa moderada ascitis. Múltiples lesiones hepáticas hipodensas de hasta 20 mm sin cambios. Posible engrosamiento del ángulo esplénico del colon. Bazo mide 15,8 cm. Adenopatías paraaórticas de hasta 12 mm sin cambios. Quiste renal izquierdo de 12 mm sin cambios. Edema perivesicular. Lesión osteolítica de borde geográfico en manubrio esternal de 29 mm sin compromiso cortical, de aspecto no agresivo y sin cambios.

Impresión:
Adenopatías cervicales bajas, mediastínicas, axilares, retrocurales y retroperitoneales, algunas de menor tamaño y otras estables respecto a estudio de noviembre de 2018. Disminución del volumen pulmonar de predominio en lóbulos superiores donde también han aparecido opacidades pulmonares, algunas de aspecto cicatricial, restantes indeterminadas. Moderado derrame pleural bilateral, mayor a izquierda, que determina atelectasias pasivas parciales de lóbulos inferiores. Leve derrame pericárdico. Moderada ascitis. Esplenomegalia de mayor tamaño respecto a TC abdomen y pelvis de hace 2 semanas atrás. Lesión osteolítica del manubrio esternal de aspecto no agresivo, sin cambios.